HALLAZGOS: Árbol tráqueo bronquial principal permeable. Patrón micronodular difuso de distribución al azar, sin cambios significativos. Se identifica un nódulo en segmento superior del lóbulo inferior izquierdo, sin variaciones, mide 14 mm. Se han hecho evidentes dos nódulos sólidos, adyacentes a la lesión de mayor tamaño, miden 4 y 6 mm. (imagen 87 y 93) No se observa derrame pleural ni neumotórax. No se identifican linfonodos mediastínicos aumentados de tamaño. Corazón y grandes vasos de tamaño normal, se identifican algunas placas ateromatosas aortocoronarias. No se observa derrame pericárdico. Hernia hiatal por deslizamiento. Múltiples lesiones osteolíticas y osteoblástica en columna y parrilla costal.
IMPRESIÓN DIAGNÓSTICA: Patrón micronodular y nódulo pulmonar izquierdo estables. Aparición de dos nódulos en el lóbulo inferior izquierdo. Metástasis óseas sin cambios.